Tomografía computada de tórax

Descripción de hallazgos:
Árbol traqueo bronquial principal de calibre principal y permeable. No se identifican masas pulmonares ni condensaciones. Nódulo de 2 mm en el segmento lateral del lóbulo medio. Nódulo de 3 mm en el segmento basal lateral del lóbulo inferior derecho. Nódulo de 3 mm en el segmento basal anterior del lóbulo inferior derecho. Nódulo de 6 mm adosado a la cisura mayor izquierda. Nódulo de 3 mm adosado a la superficie pleural en el segmento lingular inferior. Aorta torácica, arteria pulmonar y troncos arteriales supraaórticos de calibre normales y permeables. Corazón de tamaño normal, sin derrame pericárdico. No se identifican adenopatías mediastínicas.

Impresión:
Nódulos pulmonares bilaterales algunos de naturaleza indeterminada y otros adosados a la superficie pleural de aspecto benigno